Hallazgos:
Árbol traqueo-bronquial principal permeable. No se observan imágenes de condensación. Nódulo de 2 mm calcificado en el segmento medial del lóbulo medio, benigno. Retículo intralobulillar en el aspecto posterior de ambos campos pulmonares, que puede corresponder a hipoinsuflación. Superficies pleurales y pericardio sin alteraciones. Corazón de tamaño normal. Calcificaciones coronarias. Grandes vasos mediastínicos de trayecto y calibre normales, permeables. Linfonodos mediastínicos de tamaño normal. Glándula tiroides aumentada de tamaño a expensas del lóbulo izquierdo, de aspecto heterogéneo y con nódulos parcialmente calcificados, sin cambios. Esqueleto torácico sin lesiones traumáticas ni infiltrativas evidentes.

Impresión:
Bocio nodular, sin cambios. Aterosclerosis coronaria.